Descripción de hallazgos: Vía aérea principal permeable. No se observa focos de condensación. El nódulo subsólido de 5 mm del segmento apical de lóbulo superior derecho y los pequeños nódulos pulmonares bilaterales de hasta 4 mm no han variado de tamaño. No han aparecido otros nódulos. No se observa derrame pleural. Grandes vasos del mediastino permeables y de calibre conservado. Placas de ateroma parietales parcialmente calcificadas en aorta descendente. Corazón de tamaño normal. No se identifica adenopatías mediastínicas. Reservorio quimioterapia en región pectoral izquierda con catéter con extremo distal en vena innominada. Esqueleto torácico sin lesiones infiltrativas.
Impresión: Pequeños nódulos pulmonares bilaterales estables. Ateromatosis aórtica.